Tomografía computada de tórax
Hallazgos: Tráquea y bronquios principales permeables, de calibre conservado. Nódulo sólido, de 16 mm (medido en ventana pulmonar), que no realza en los controles sucecivos post medio de contraste. Adyacente a él se observan dos nódulos calcificados, de 13 mm de diametro aproximadamente. Nódulos sólido bien definido, en segmento apical del LSI, presente en estudio previo. Nódulo sólido de 3 mm en el segmento apicoposterior del LSI y otro de igual tamaño en el segmento basal lateral del LID. Densidades lineales de aspecto atelectásico en LSD. Leve nfisema paraseptal en LSD. Grandes vasos mediastínicos de calibre conservado. La arteria pulmonar mide 27 mm, la aorta ascendente 30 mm y la descendente 25 mm. Escasas calcificaciones aórticas. Corazón de tamaño normal. Stent proyectado en arteria coronaria izquierda, con calcificaciones en ramas distales. No se observan linfonodos mediastínicos, hiliares ni parietales aumentados de tamaño. Pleura y pericardio sin alteraciones. Estructura ósea sin hallazgos significativos.
Impresión: Control nódulo pulmonar de aspecto benigno (no realza con medio de contraste), estable en tamaño. Nódulos calicificados de aspecto benigno. Pequeños nodulos pulmonares sólidos de naturaleza indeterminada. Leve enfisema pulmnonar.